HALLAZGOS: Árbol traqueobronquial principal permeable. Pulmones sin imágenes de condensación. No han aparecido nódulos sospechosos. Nódulo sólido de 3 mm en el segmento posterior del LII (Imagen 208), sin cambios. No se observa derrame pleural. Corazón de tamaño normal. Pericardio sin alteraciones. Grandes vasos mediastínicos de trayecto y calibre normal. No se observa linfonodos mediastínicos aumentados de tamaño. Pequeña hernia hiatal. No se aprecia lesiones óseas traumáticas ni infiltrativas.
IMPRESIÓN DIAGNÓSTICA: Examen sin evidencia de diseminación en el tórax.